Tomografía computada de tórax
Hallazgos: Árbol traqueo-bronquial principal permeable. Pulmones adecuadamente insuflados, sin imágenes de condensación ni nódulos sospechosos. Fibrosis posicional aspecto medial del segmento basal posterior del lóbulo inferior derecho adyacente a osteofitos prominentes de la columna dorsal. Atelectasia subsegmentaria basal derecha. No se identifica derrame pleural. Corazón de tamaño normal. Pericardio sin alteraciones. Aumento de calibre del tronco de la arteria pulmonar, mide 30 mm de diámetro. No se observan linfonodos mediastínicos mayores a 10mm. Adenopatías paracardiacas alargadas levemente aumentada de tamaño hasta 9 mm. Esqueleto torácico sin lesiones traumáticas ni infiltrativas evidentes. Cambios degenerativos de la columna dorsal.
Impresión: Adenopatías paracardiacas, inespecíficas. Signos sugerentes de hipertensión pulmonar.